INFORME DE TC DE TÓRAX
HALLAZGOS: Se obtiene contraste adecuado de la arteria pulmonar y sus ramas hasta nivel segmentario. El tronco de la arteria pulmonar se observa de calibre normal. No se observa defecto de llene sugerente de trombo. Cámaras cardiacas de tamaño normal. No se observa focos de condensación pulmonar. Nodulo de 4,8 mm de diámetro en el segmento superior del lobulo inferior derecho. El árbol traqueo bronquial principal se observa permeable.
IMPRESIÓN: Examen negativo para trombo-embolismo pulmonar. Nodulo pulmonar de naturaleza indeterminada en el lobulo inferior derecho.